Informe de TC de tórax

Hallazgos:
Árbol traqueo-bronquial principal permeable. No se identifica focos de condensación ni nódulos sospechosos. Bandas atelectásicas bibasales. Superficies pleurales y pericardio sin alteraciones. Corazón de tamaño normal. Grandes vasos mediastínicos de trayecto y calibre normales. Placas ateromatosas calcificadas en el arco aórtico, aorta descendente, tronco braquiocefálico y arterias subclavias. No se observan linfonodos mediastínicos aumentados de tamaño. Esqueleto torácico sin lesiones traumáticas ni infiltrativas evidentes. Espondilosis dorsal.

Impresión diagnóstica:
Atelectasias subsegmentarias bibasales. Ateromatosis aórtica y supraaórtica.